TC DE TÓRAX

HALLAZGOS:
Árbol tráqueo-bronquial principal permeable. Grandes vasos mediastínicos de trayecto y calibre normal. Ateromatosis aórtica y de troncos supraaórticos. En este control se observa significativa disminución de las opacidades en vidrio esmerilado centrolobulillares descritas en examen previo. Persiste opacidad nodular de aproximadamente 7 mm en segmento apico posterior del LSI, sin evidencia de cavitación actualmente. No hay nuevas imágenes nodulares o cavitaciones. Fenómenos hipoventilatorios en el aspecto posterior de ambos lóbulos inferiores que revierte en decubito prono Leve enfisema pulmonar No se observa derrame pleural. No se observa linfonodos mediastínicos aumentados de tamaño. Corazón de tamaño normal. Aumento de tamaño de la tiroides. Cambios degenerativos en columna dorsal.

IMPRESIÓN:
Disminución opacidades centrolobulillares descrita en examen previo, resolucion del foco en vidrio esmerilado del LII. Opacidad nodular del LSI, de menor tamaño, y con resolucion de cavitación. Ateromatosis aórtica y de troncos supraaórticos Bocio difuso.